Hallazgos: Árbol traqueo-bronquial principal permeable. Se identifican focos de condensación en el segmento posterior del lóbulo superior derecho y en segmento superior del lóbulo inferior derecho. Se identifican algunas áreas de retículo subpleural en ambas bases y la periferia del lóbulo superior izquierdo, sin cambios. Leve derrame pleural derecho, no se identifica derrame pericárdico. Corazón aumentada tamaño, a expensas de la aurícula derecha. El tronco arteria pulmonar mide 39 mm, sin cambios. Grandes vasos mediastínicos de trayecto y calibre normales. Ateromatosis calcificada aórtica y coronaria. Linfonodos mediastínicos de tamaño normal. Esqueleto torácico sin lesiones.
Impresión: Neumonía multifocal con patrón indeterminado para CoVID 19. Áreas de retículo pulmonar , pues en contexto de enfermedad pulmonar intersticial difusa, sin cambios con respecto estudio previo. Leve derrame pleural derecho. Aumenta calibre la arteria pulmonar, que muestra contexto de hipertensión pulmonar, sin cambios con respecto estudio previo. Ateromatosis cálcica aórtica y coronaria.